Descripción de hallazgos:
Arterio-esclerosis aórtica. Troncos supraaórticos permeables y de calibre conservado. Dilatación de aorta ascendente y descendente, con trombosis parcial en el cayado y la aorta descendente. El diámetro máximo es de 6.6 cm. en el cayado aórtico. La medida de la aorta son las siguientes. Segmento Medida (mm) Anillo valvular aórtico 28 Porción sinusal 45 Unión sino-tubular 35 Aorta ascendente 49 Arco aórtico transverso 66 Aorta descendente proximal 53 Aorta descendente distal 50 Aorta a la altura del tronco celíaco 27 Aorta infrarrenal 26 Arteria mesentérica superior, tronco celíaco y arterias renales permeables. Corazón de tamaño normal. Arteria pulmonar de calibre conservado, mide 27 mm. Linfonodos hiliares y mediastínicos normales. Enfisema pulmonar de predominio centrolobulillar Engrosamiento bronquial bilateral. Nódulo de 8 mm. en el segmento superior del lóbulo inferior izquierdo. No se observa derrame pleural.

Impresión:
Dilatación de aorta torácica, mayor en el cayado y la aorta descendente con diámetro máximo de 66 mm. Enfisema pulmonar. Nódulo pulmonar izquierdo de naturaleza indeterminada.